Tomografía computada de tórax

Descripción de hallazgos:
Árbol tráqueo-bronquial principal permeable. Grandes vasos mediastínicos de trayecto y calibre normal. Pulmones bien insuflados, sin imágenes de condensación ni nódulos. Bronquiectasias cilíndricas en el lóbulo medio e inferior derecho, asociada a algunos nódulos centrolobulillares que podrían corresponder a impactacion mucosa de la vía aérea. No se observa derrame pleural. No se observa linfonodos mediastínicos aumentados de tamaño. Corazón de tamaño normal.

Impresión:
Bronquiectasias cilíndricas en los segmentos descritos.